TC DE TÓRAX
DESCRIPCIÓN DE HALLAZGOS: Examen técnicamente adecuado, con buena opacificación de la arteria pulmonar y sus ramas. No se observan defectos de llene compatibles con trombos. Dilatación de las ramas principales de la arteria pulmonar Ventrículo izquierdo aumentado de tamaño. Pequeñas placas parietales calcificadas en aorta y vasos coronarios. No se observan linfonodos mediastínicos aumentados de tamaño. Superficies pleurales y pericardio sin alteraciones. Árbol traqueo-bronquial principal permeable. Extensos focos en vidrio esmerilado , asociado a áreas de relleno alveolar, comprometiendo todos los lóbulos pulmonares Enfisema paraseptal leve apical derecho. Esqueleto torácico sin lesiones agresivas. Espondilosis multisegmentaria.
IMPRESIÓN: Examen sin evidencias de tromboembolia pulmonar. Hallazgos compatibles con neumonía multifocal por covid-19. Leve enfisema pulmonar.